Tomografía computada de tórax
Descripción de hallazgos: Examen técnicamente adecuado, con buena opacificación de la arteria pulmonar y sus ramas. Defectos de llene centrales de las ramas arteriales para los segmentos posteriores del lóbulo inferior derecho, las que se encuentran dilatadas. No se observa otros defectos de llene en el árbol arterial pulmonar compatibles con trombos. Tronco de la arteria pulmonar de 27 mm de diámetro. Cámaras cardiacas de tamaño conservado, con relación VD/VI < 1. Grandes vasos mediastínicos sin alteraciones. No se observa linfonodos mediastínicos aumentados de tamaño. Adenopatía hiliar pulmonar derecha de 18 mm, no visible en estudio previo. Ha aparecido derrame pleural leve bilateral. Pericardio sin alteraciones. Árbol traqueo-bronquial principal permeable. Pulmones hipoinsuflados. Atelectasias y algunas opacidades en vidrio esmerilado bibasales, posiblemente en contexto de hipoinsuflación. No hay imágenes categóricas de condensación. Esqueleto torácico sin lesiones destructivas ni infiltrativas evidentes. Glándula tiroides aumentada difusamente de tamaño, con múltiples imágenes nodulares hipodensas algunas con calcificaciones, sin cambios. Reservorio de quimioterapia pectoral derecho, con catéter cuyo extremo distal se ubica en aurícula derecha. Leve ascitis.
Impresión diagnóstica: Tromboembolismo pulmonar de ramas segmentarias del pulmón derecho de aspecto agudo y sin signos de sobrecarga de cavidades cardíacas. Atelectasias y algunas opacidades en vidrio esmerilado pulmonares en ambos lóbulos inferiores, posiblemente en contexto hipoventilatorio. Aparición de derrame pulmonar bilateral de leve cuantía. Adenopatía a pulmonar hiliar derecha, no evidente en estudio previo. Bocio multinodular.